Informe de TC de tórax

Hallazgos:
Árbol tráqueo-bronquial principal permeable. Los pequeños nódulos pulmonares sólidos del segmento basal lateral del lóbulo inferior derecho, segmento basal posterior del lóbulo inferior izquierdo y del lóbulo medio no han variado significativamente su tamaño (imágenes 113, 115 y 127). No han aparecido nuevos nódulos. No se observa focos de condensación. La bula subpleural derecha ha disminuido su tamaño hasta 2 cm (medía 4 cm), y está asociada a bandas de aspecto cicatricial. Corazón de tamaño normal. No se observa derrame pericárdico. Calcificaciones coronarias. Grandes vasos mediastínicos de calibre y trayecto conservado. Placas de ateroma parietales aórticas. No se observa engrosamiento ni derrame pleural. No se observa linfonodos hiliares o mediastínicos aumentados de tamaño. No se observa lesiones óseas traumáticas o destructivas. Pequeño nódulo tiroideo izquierdo hipodenso, no presenta cambios significativos.

Impresión diagnóstica:
Pequeños nódulos pulmonares, sin cambios significativos desde 2014.